TC de tórax
Descripción de hallazgos: Traquea y bronquios principales permeables, de calibre y trayecto conservados. Opacidades en vidrio esmerilado bilateral, simétrico, de predominio superior, con relativo respeto subpleural. No se observan imágenes quísticas ni de condensación.asociadas. Se identifican 3 nódulos parenquimatosos, uno de ellos ubicado en el segmento medial del lóbulo inferior derecho, presenta contornos bien delimitados y mide 5 mm de diámetro. Los otros 2 nódulos se visualizan en la periferia del segmento lingular lateral, presentan densidad de vidrio esmerilado, bordes mal definidos y miden 8 mm y 5 mm de diámetro. Atelectasias, subsegmentarias bibasales aisladas. Grandes vasos mediastínicos de calibre y trayecto conservados. Corazón de tamaño normal. No se observa derrame pericárdico. Esófago normosituado sin alteraciones. No se observan adenopatías mediastínicas ni hiliares. Estructuras óseas de aspecto normal.
Impresión: Las opacidades pulmonares descritas son compatibles con un compromiso infeccioso por Pneumocystis Jiroveci. Nódulos pulmonares de aspecto inespecífico, mas probablemente en el mismo contexto infeccioso.